Hallazgos: Hemidiafragma izquierdo ascendido. Árbol traqueo-bronquial principal permeable. No se observa imágenes de condensación ni nódulos sospechosos. Fibrosis cortical anterior en língula superior, consistente con cambios por radioterapia. Superficies pleurales y pericardio sin alteraciones. Corazón aumentado de tamaño de forma global. Ateromatosis cálcica aortocoronaria y de los vasos supraaórticos. Trombosis crónica no recanalizada la vena yugular interna derecha, asociada a una imagen en forma de cordón a nivel de su unión con la vena cava superior, y un trombo pediculado de 8 mm en la aurícula derecha adosada al septo interauricular, sin cambios. El resto de los vasos mediastínicos de trayecto y calibre conservados. Adenopatías en mediastino supraórtico, la mayor tamaño anterior a la vena cava superior mide 15 mm, adenopatía cervical baja derecha de 11 mm. Barras y tornillos transpediculares posteriores en columna dorsocervical. Fractura por aplastamiento anterior del cuerpo vertebral T2, estable. Se observan dos imágenes líticas en relación al platillo vertebral superior de T3, con importante componente de partes blandas, al comparar con estudios previos a dicho compromiso no estaba presente en tal magnitud en la tomografía de marzo 2017. Imagen hipodensa nodular en el lóbulo tiroideo izquierdo de aproximadamente 8 mm, sin cambios.
Impresión: Imágenes líticas con componente de partes blandas en platillo vertebral superior de T3, con mayor compromiso al comparar con imágenes de marzo de 2017, en el contexto de espondilodiscitis en tratamiento. Atelectasia subsegmentaria de aspecto crónico en língula superior Cardiomegalia. Ateromatosis cálcica aortocoronaria. Nódulo tiroideo izquierdo estable. Trombosis crónica no recanalizada de la vena yugular interna derecha, trombo pediculado adosado al septo interauricular en aurícula derecha.